TOMOGRAFÍA COMPUTADA DE TÓRAX
HALLAZGOS: Vía aérea principal permeable. Leve engrosamiento de las paredes bronquiales. No se observan imágenes de condensación. Enfisema paraseptal y centrolobulillar bilateral, de predominio en lóbulos superiores. Opacidades reticulares finas en la periferia de ambos campos pulmonares, mayor en los lóbulos inferiores, asociado bronquioloectasias por tracción y a algunos focos de panalización en los lóbulos inferiores Banda parenquimatosa densa en el segmento superior del lóbulo inferior derecho asociado a nódulos calcificados de hasta 10 mm y bronquiectasias. No se observa derrame pleural. Grandes vasos mediastínicos permeables y de calibre normal, con algunas placas de ateroma parietales aórticas. Corazón de tamaño normal. Calcificaciones en arterias coronarias. No se observa linfonodos mediastínicos mayores de 10 mm.
IMPRESIÓN: Enfermedad pulmonar difusa con elementos de fibrosis asociada a enfisema pulmonar. Atelectasia cicatricial en el segmento superior del lobulo inferior derecho. Ateromatosis cálcica de aorta y de arterias coronarias